INFORME DE TC DE TÓRAX
HALLAZGOS: Árbol tráqueo-bronquial principal permeable. Grandes vasos mediastínicos de trayecto y calibre normal. Pulmones bien insuflados, sin sombras de condensación. Nódulo subpleural de 4mm en el segmento posterior basal del lobulo inferior derecho. Nódulo periférico de 3 mm en el segmento basal posterior del lobulo inferior derecho. Nódulo de 2 mm en el segmento posterior del lobulo superior derecho. Nódulo de 2 mm en el segmento lateral del lobulo medio. Nodulo de 4,5 mm en el segmento superior del lobulo inferior izquierdo. Nodulo subpleural de 7 mm en el segmento basal posterior del lóbulo inferior izquierdo. Nódulo de densidad calcica, de 3 mm en el segmento basal lateral del lobulo inferior derecho. Nódulo de densidad calcica, de 2 mm en el segmento superior del lobulo inferior derecho. Nódulo de densidad calcica, de 3 mm en el segmento posterior del lobulo superior derecho. Nódulo de densidad calcica, de 2 mm en el segmento apico posterior del lobulo superior izquierdo. Nódulo de densidad calcica, de 3 mm en el segmento basal anteromedial del lobulo inferior izquierdo. No se observa derrame pleural. No se observa linfonodos mediastínicos aumentados de tamaño. Corazón de tamaño normal. Cateter de quimioterapia con su extremo distal en vena cava superior.
IMPRESIÓN: Nodulos pulmonares de densidad calcica (pueden corresponder a granulomas o metástasis de osteosarcoma). Nodulos pulmonares no calcificados, de naturaleza indeterminada.